TOMOGRAFÍA COMPUTADA DE TÓRAX
HALLAZGOS: Examen técnicamente adecuado, con buena opacificación de la arteria pulmonar y sus ramas. Se observan defectos de llene centrales en el árbol arterial pulmonar compatibles con trombos, en la rama para el lóbulo inferior izquierdo y sus ramas segmentarias basales, en la rama lingular y en una rama subsegmentaria basal posterior derecha. Tronco de la arteria pulmonar de 28 mm de diámetro. Cámaras cardiacas de tamaño levemente aumentado, con relación VD/VI < 1. Aorta permeable, de calibre normal, con calcificaciones parietales. No se observan adenopatías mediastínicas ni hiliares. No se observa derrame pericárdico ni neumotórax. Árbol traqueo-bronquial principal permeable. Pulmones adecuadamente insuflados, con pequeño foco de condensación en segmento basal posterior izquierdo, asociado a engrosamiento peribronquial, a densidad en vidrio esmerilado y a derrame pleural laminar. Banda atelectásica basal derecha.
IMPRESIÓN: Tromboembolismo pulmonar de aspecto agudo con probable pequeño infarto pulmonar basal izquierdo. Derrame pleural laminar izquierdo. Leve cardiomegalia.